TC de tórax

Hallazgos:
Árbol tráqueo bronquial permeable. Parénquima pulmonar sin nódulos ni masas pulmonares. Fenómenos hipoventilatorios posteriores en ambos pulmones. Importante ascenso diafragmático izquierdo. Cámaras cardiacas de tamaño normal. Calcificaciones de las arterias coronarias. Aorta de trayecto y calibre habitual con algunas calcificaciones parietales. No se observan adenopatías mediastínicas. Calcificación del lóbulo tiroideo izquierdo de aproximadamente 8 mm. Cambios degenerativos en ambas articulaciones glenohumerales, caracterizado por deformidad de las cabezas humerales y múltiples imágenes cistoideas subcondrales.

Impresión diagnóstica:
Ascenso diafragmático izquierdo, posiblemente secundario a parálisis subfrenica. Ateromatosis calcica aortica y de arterias coronarias.